INFORME DE TC DE TÓRAX

HALLAZGOS:
Estudio técnicamente adecuado, con buena opacificación de la arteria pulmonar y de sus ramas principales. No se identifican defectos de llene en el árbol arterial pulmonar sugerentes de trombos. Corazón de tamaño global normal. Tronco de la arteria pulmonar de calibre normal, mide 25 mm. Aorta torácica sin alteraciones parietales significativas, presenta un calibre máximo de 39 mm en segmento ascendente. Troncos supraaórticos permeables y de calibre conservado, algo elongados. Pericardio fino, sin derrame. No se observa derrame pleural. No se identifican adenopatías mediastínicas. Vía aérea central principal permeable. No se observan focos de condensación. Bandas atelectasicas bilaterales, con atelectasia parcial de aspecto cicatricial de segmento medial del lóbulo medio. Esqueleto torácico sin lesiones agresivas. Hernia hiatal, con ascenso del estómago al tórax. Pequeña área hipodensa renal derecha visualizada parcialmente en este estudio, inespecífica.

IMPRESIÓN DIAGNÓSTICA:
Estudio sin evidencia de tromboembolismo pulmonar. Hernia hiatal.